Tomografía computada de tórax
Hallazgos: Tráquea y bronquios principales permeables y de calibre normal. No se observan nódulos pulmonares ni focos de condensación. Linfonodos mediastínicos e hiliares de tamaño normal. Ganglio supraclavicular izquierdo de menor tamaño que en estudio previo. Aorta y arteria pulmonar permeables, de calibre conservado. Falta de representación de la vena yugular y del tronco venoso braquiocefálico a izquierda, sin cambios. Corazón de tamaño normal. Leve derrame pericárdico, sin cambios. Hernia hiatal por deslizamiento y hernia diafragmática posterior derecha con contenido adiposo, sin cambios. Reservorio de quimioterapia en pared torácica anterior izquierda con catéter con extremo en vena cava superior.
Impresión diagnóstica: Leve disminución de tamaño de linfonodo supraclavicular izquierdo.